Descripción de hallazgos:
Los nódulos pulmonares han disminuido levemente de tamaño al comparar con estudio previo, por ejemplo un nódulo del lóbulo superior derecho que medía 18 mm mide 16 mm, otro en el lóbulo inferior derecho que medía 22 mm, mide 21 mm y uno de segmento superior del lóbulo inferior que medía 18 mm, mide 15 mm. No se han agregado otros nódulos pulmonares. No se observa derrame pleural. Corazón y grandes vasos sin cambios. Ateroesclerosis aórtica y de arterias coronarias. Signos de trombosis venosa crónica del tronco braquiocefálico izquierdo. Linfonodos hiliares y mediastínicos menores de 10 mm, sin cambios.

Impresión diagnóstica:
Leve disminución de tamaño de los nódulos pulmonares en control.